Tomografía computada de tórax
Hallazgos: Árbol traqueo-bronquial principal permeable. No se observan imágenes de condensación ni nódulos sospechosos. Fino retículo en zonas de declive, con respeto subpleural, que posiblemente está en contexto de hipoinsuflación. Superficies pleurales y pericardio sin alteraciones. Corazón de tamaño normal. Grandes vasos mediastínicos de calibre y trayecto conservados. No se identifican linfonodos mediastínicos aumentado de tamaño. No se observan lesiones óseas infiltrativas ni destructivas. Cambios degenerativos de columna dorsal. Pequeña hernia hiatal por deslizamiento.
Impresión diagnóstica: Examen sin hallazgos sugerentes de un proceso infeccioso en el tórax. Pequeña hernia hiatal.